TOMOGRAFÍA COMPUTADA DE TÓRAX
HALLAZGOS: Artefacto por movimiento respiratorio y cardíaco. Buena opacificación de la arteria pulmonar y sus ramas. No se observa defectos de llene en el árbol arterial pulmonar compatibles con trombos. Tronco de la arteria pulmonar mide 26 mm de diámetro. Cámaras cardíacas y de tamaño conservado, con relación VD/ VI menor a 1. No se observa derrame pericárdico. Restantes vasos mediastínicos sin alteraciones. No se observa linfonodos mediastínicos aumentados de tamaño. Aumento de tamaño linfonodos axilares y retropectorales bilaterales hasta 25 mm. Leve derrame pleural izquierdo. Árbol traqueo-bronquial principal permeable. No se observa focos de condensación ni nódulos sospechosos. Atelectasias bibasales y subsegmentarias en el lóbulo medio y língula. Esqueleto torácico sin lesiones.
IMPRESIÓN: Examen sin evidencias de tromboembolismo pulmonar. Leve derrame pleural izquierdo. Atelectasias bibasales y subsegmentarias en lóbulo medio y língula. Linfonodos axilares y retropectorales levemente aumentados de tamaño.